Hallazgos: Árbol tráqueo-bronquial principal permeable. Grandes vasos mediastínicos de trayecto y calibre normal. Opacidad en vidrio esmerilado de aproximadamente 20mm, en el ápice pulmonar derecho. Bandas atelectasicas en el segmento basal anterior del lóbulo inferior derecho. Condensaciones atelectasicas en los segmentos singular superior e inferior y lóbulo inferior izquierdo. Nodulo calcificado de 4mm en el segmento basal posterior del LID Derrame pleural moderado izquierdo, con engrosamiento y realce de la pleura. No se observa neumotórax. Adenopatías a nivel de la ventana aortopulmonar y subcarinal, de hasta 11mm. Linfonodos calcificados calcificados hiliares derechos. Corazón de tamaño normal.
Impresión diagnóstica: Derrame pleural moderado en pulmón izquierdo loculado, asociado a condensaciones del lóbulo inferior en segmentos descritos. Adenopatías en ventana aortopulmonar y subcarinal Opacidad en vidrio esmerilado en ápice derecho de naturaleza indeterminada. Nódulo calcificado de aspecto benigno. Bandas atelectasicas subsegmentarias en base derecha.